Tomografía computada de tórax

Descripción de hallazgos:
Examen técnicamente adecuado, con buena opacificación de la arteria pulmonar y sus ramas. No se observan defectos de llene en el árbol arterial pulmonar compatibles con trombos. Tronco de la arteria pulmonar aumentado de calibre hasta 42 mm, sin cambios. Cámaras cardiacas de tamaño conservado, con relación VD/VI < 1. Aorta de calibre normal. Ateromatosis cálcica aórtica y de vasos supra aórticos. Adenopatía paratraqueal inferior derecha de hasta 12 mm sin cambios. Adenopatía hiliar derecha de hasta 12 mm. Pericardio sin lesiones. Ha aparecido derrame pleural bilateral leve, tabicado a derecha, en donde se observa además componente intracisural. Placa pleural calcificada en lóbulo superior derecho, sin cambios. Árbol traqueo-bronquial principal permeable. Engrosamiento bronquial bilateral. Se observa aumento de tamaño de la masa en el segmento apical del lóbulo superior derecho, abarcando gran parte de este lóbulo, que mide actualmente 82 x 94 x 100 mm en sus diámetros transverso, anteroposterior y longitudinal respectivamente (previamente 44 x 50 x 50 mm), presentando un centro hipodenso de aproximadamente 57 x 69 x 71 mm, contactando actualmente el mediastino y extendiéndose al plano muscular de la pared toráxica, erosionando el arco posterior de la primera y segunda costilla derecha. Enfisema centrolobulillar sin cambios. Imagen hipodensa lineal no realzante en el segmento VI hepático y quistes hepáticos.

Impresión:
Examen sin evidencias de tromboembolismo pulmonar. Extensa masa del lóbulo superior derecho abscedada, de mayor tamaño que en examen previo. Derrame pleural bilateral, tabicado a derecha. Adenopatías mediastínicas e hiliar derecha. Resto del examen sin cambios significativos.